Hallazgos: Artefacto de movimiento respiratorio. Árbol traqueo-bronquial principal permeable. Pulmones poco insuflados. No se observan focos de condensación ni nódulos sospechosos. Opacidades atelectásicas en el aspecto posterior de ambas bases pulmonares. Superficies pleurales y pericardio sin alteraciones. Corazón de tamaño normal. Grandes vasos mediastínicos de trayecto y calibre conservados. No se observan linfonodos mediastínicos mayores de 10 mm. Esqueleto torácico sin lesiones traumáticas ni destructivas.
Impresión: Examen sin hallazgos patológicos significativos.